TC de tórax
Hallazgos: Examen técnicamente adecuado, con buena opacificación de la arteria pulmonar y sus ramas. No se observan defectos de llene en el árbol arterial pulmonar compatibles con trombos. Tronco de la arteria pulmonar de 26 mm de diámetro. Cámaras cardiacas de tamaño conservado, con relación VD/VI < 1. Grandes vasos mediastínicos sin alteraciones. No se observan linfonodos mediastínicos aumentados de tamaño. Superficies pleurales y pericardio sin alteraciones. Árbol traqueo-bronquial principal permeable con leve engrosamiento parietal. Atelectasias bibasales. Leve enfisema de predominio centrolobulillar en lóbulos superiores. Opacidades centrolobulillares en vidrio esmerilado en ambos lóbulos superiores y pequeños nódulos con cavitación central. Esqueleto torácico sin lesiones traumáticas ni infiltrativas evidentes. Implantes mamarios bilaterales, con enfisema de partes blandas periprotésico.
Impresión: Examen sin evidencias de tromboembolía pulmonar. Signos de enfermedad pulmonar asociada a habito tabáquico (enfisema, bronquiolitis respiratoria e Histiocitosis de células de Langerhans)